Informe de TC de tórax

Hallazgos:
Vía aérea central permeable. Disminución de volumen, opacidades lineales y nódulos pulmonares en ambos lóbulos superiores, no se observan áreas de condensación ni lesiones cavitarias. Respecto a estudio previo no hay diferencias significativas. Bronquiectasias cilíndricas asociadas a dilataciones vasculares transpleurales en el segmento inferior de la língula. No hay derrames pleural ni pericárdico. Corazón y vasos del mediastino de calibre y trayecto normal. No se demostró linfoadenopatías hiliares ni mediastínicas. Catéter subcutáneo de derivación por la pared toracoabdominal anterior. Sonda enteral por esófago torácico con extremo distal a nivel gástrico.

Impresión:
Múltiples nódulos pulmonares, y opacidades parenquimatosas pulmonares de aspecto residual y predominio en lóbulos superiores, que no han variado significativamente. Bronquiectasia asociada a un vaso colateral tras pleural dilatado en segmento inferior de la língula, sin cambios significativos. Sonda enteral por esófago torácico con extremo distal dirigido hacia abdomen.